Tomografía computada de tórax

Hallazgos:
Árbol traqueo-bronquial principal permeable, con engrosamiento difuso de las paredes bronquiales. Pulmones sin imágenes de condensación, con algunos nódulos centrolobulillares, varios con morfología de árbol en brote en segmento apical del lóbulo superior derecho, lóbulo medio, segmento basal anterior del lóbulo inferior derecho y, especialmente en segmento basal posterior del lóbulo inferior izquierdo, asociados a tapones mucosos en bronquios subsegmentarios. No se observa nódulos pulmonares sospechosos. Imagen quística de 8 mm en segmento basal lateral del lóbulo inferior izquierdo. No se observa derrame pleural. Finas calcificaciones pleurales apicales. Corazón de tamaño normal. Grandes vasos mediastínicos de trayecto y calibre normales, con escasas placas ateromatosas calcificadas en arco aórtico y nacimiento de arteria subclavia. El tronco de la arteria pulmonar mide 21mm de diámetro. No se observan linfonodos mediastínicos aumentados de tamaño. Esqueleto torácico sin lesiones de aspecto agresivo. Fractura del 10mo arco costal posterior derecho. Discreta disminución de altura de la plataforma superior de L2. En porciones visibles de abdomen, se evidencia un nódulo suprarrenal izquierdo de 28mm, con densidad espontánea de -3,7 UH.

Impresión:
Signos de compromiso inflamatorio de la vía aérea pequeña. Ateromatosis aórtica leve. Nódulo suprarrenal izquierdo, sugerente de adenoma